Informe de TC de tórax

Hallazgos:
Vía aérea principal permeable. Cambios cicatriciales postquirúrgicos en el lóbulo superior derecho, sin cambios. Pequeños nódulos pulmonares sólidos bilaterales de hasta 2 mm, sin cambios significativos. No se identifican focos de condensación, derrame pleural ni neumotórax. Corazón de tamaño normal. Calcificaciones de la válvula aórtica. Grandes vasos del mediastino de calibre normal. Ateromatosis cálcica aórtica y de troncos supra aórticos. No se observa adenopatías mediastínicas. No se observa lesión ósea traumática ni destructiva en el esqueleto torácico. Resto del examen no muestra cambios significativos.

Impresión:
Examen sin hallazgos sugerentes de recidiva de su enfermedad. Pequeños nódulos pulmonares sin variaciones. Ateromatosis cálcica aórtica y de troncos supra-aórticos.